TC de tórax
Descripción de hallazgos: Secreciones en tráquea, bronquios principales y bronquios segmentarios de los lóbulos inferiores. Restantes bronquios segmentarios permeables. Tubo traqueal con extremo distal a 17 mm de la carina. Lóbulos inferiores con áreas parcheadas de opacidades en vidrio esmerilado y discretas condensaciones atelectásicas. Nódulo de 8 mm en LID (imagen 158). Pleuras y pericardio sin derrame. Corazón de tamaño normal. Grandes vasos mediastínicos de trayecto y calibre normales. Ateromatosis aortocoronaria y de ramas principales. No se observan linfonodos mediastínicos aumentados de tamaño. Esqueleto torácico sin lesiones traumáticas ni infiltrativas evidentes. Tiroides con nódulos hiperdensos bilaterales con calcificaciones.
Impresión: Hallazgos bronquiales y de los lóbulos pulmonares inferiores compatibles con aspiración. Nódulo en el LID, de naturaleza indeterminada. Ateromatosis aortocoronaria y de ramas principales. Nódulos tiroideos bilaterales.